TC de tórax

Hallazgos:
Árbol traqueo bronquial principal permeable. Engrosamiento bilateral de las paredes bronquiales. Enfisema de predominio centrolobulillar de mayor cuantía en lóbulos superiores con algunas bulas, la mayor de 8.5 cms en el lóbulo superior derecho. Atenuación en vidrio esmerilado y algunas áreas de árbol en brote en ambos lóbulos superiores y focos de relleno alveolar bibasales. Bronquielectasias periféricas bibasales. Derrame pleural laminar basal izquierdo. Pericardio sin alteraciones. Aumento de tamaño relativo del ventrículo derecho, con aumento de calibre del tronco de la arteria pulmonar, de hasta 37 mm, compatible con hipertensión pulmonar. Calcificaciones coronarias. Marcapaso bicameral con electrodos en ventrículo derecho y electrodos epicárdicos. Aorta de calibre y trayecto normal. Ateromatosis cálcica aórtica y en vasos supra aórticos. No se observan linfonodos mediastínicos aumentados de tamaño. No se observa lesiones óseas traumáticas ni infiltrativas evidentes.

Impresión:
Vidrio esmerilado bilateral y relleno alveolar que pueden corresponder a un proceso inflamatorio infeccioso. Enfisema pulmonar. Signos de hipertensión pulmonar. Algunos cambios fibróticos bibasales. Derrame pleural laminar basal izquierdo. Ateromatosis aorto coronaria.